Tomografía computada de tórax
Descripción de hallazgos: Adquisición en espiración. Árbol traqueo-bronquial principal permeable. Secreciones traqueales. Atelectasias pasivas basales subsegmentarias. Tenues opacidades en vidrio esmerilado en el segmento ápico-posterior del LSI, inespecíficas. No se observan nódulos sospechosos. Derrame pleural bilateral leve. Pericardio sin alteraciones. Corazón de tamaño normal. Como variante anatómica la arteria vertebral izquierda emerge directamente de la aorta entre la carótida común y subclavia izquierdas. Resto de los grandes vasos mediastínicos de trayecto y calibre normales. Ateromatosis aórtica y severa ateromatosis de arterias coronarias. No se observan calcificaciones en la porción tubular de la aorta ascendente No se observan linfonodos mediastínicos aumentados de tamaño. Esqueleto torácico sin lesiones traumáticas ni infiltrativas evidentes.
Impresión: Derrame pleural bilateral leve y atelectasias pasivas basales subsegmentarias. Tenues opacidades en vidrio esmerilado en el segmento ápico-posterior del LSI, inespecíficas. Ateromatosis aórtica y severa ateromatosis de arterias coronarias.